TC de tórax
Hallazgos: Vía aérea principal permeable. No se observan focos de condensación ni nódulos sospechosos. Cisura accesoria lingular como variante. Nódulos poligonales pericisurales y subpleurales bilaterales menores de 5 mm, con características de linfonodos intrapulmonares. Superficies pleurales y pericardio sin alteraciones. Corazón de tamaño normal. Grandes vasos mediastínicos de trayecto y calibre conservado. No se observan linfonodos aumentados de tamaño. Nódulo hipodenso de 8 mm en el lóbulo tiroideo izquierdo. Litiasis de 7 mm en la vesícula biliar. Esqueleto torácico sin lesiones de aspecto agresivo.
Impresión: Sin hallazgos pulmonares de significado patológico. Nódulo tiroideo izquierdo. Colecistolitiasis.